TC DE TÓRAX

DESCRIPCIÓN DE HALLAZGOS:
Vía aérea principal. No se observa focos de condensación ni nódulos pulmonares. Leve neumotórax izquierdo. No se identifica imágenes quísticas pulmonares u otras lesiones similares. No se observa derrame pleural. Grandes vasos mediastínicos. Corazón de tamaño normal. No se observa adenopatías. Esqueleto torácico sin lesiones.

IMPRESIÓN DIAGNÓSTICA:
Leve neumotórax izquierdo.